INFORME DE TC DE TÓRAX
HALLAZGOS: Artefacto de movimiento respiratorio y adquisición en espiración. Árbol tráqueo-bronquial principal permeable. Leve dilatación e irregularidad de las paredes de los bronquios del lóbulo superior y medio. Pulmones sin imágenes de condensación. Nódulos sólidos bilaterales de hasta 6 mm, el mayor paracisural derecho. Calcificación pleural de 6 mm en el segmento anterior del LSI, inespecífica. No se observa derrame pleural. No se observa linfonodos mediastínicos aumentados de tamaño. Grandes vasos mediastínicos de trayecto y calibre normal. Corazón de tamaño normal. Ateromatosis aórtica y coronaria. Signos de cirugía de revascularización miocárdica. Alambres de esternotomía bien alineados. Fractura no consolidada del 11mo arco costal posterior derecho.
IMPRESIÓN DIAGNÓSTICA: Pequeños nódulos pulmonares bilaterales indeterminados. Ateromatosis aortocoronaria.